Informe de TC de tórax
Descripción de hallazgos: Cánula traqueal a 36 mm de la carina. Vía aérea central principal permeable. Secreciones en tráquea distal, bronquio fuente derecho y segmentos basales posterior y medial del lóbulo inferior derecho. Se asocia a engrosamiento septal de similar distribución. Numerosas bronquiectasias cilíndricas bilaterales, evidentes en ambos lóbulos inferiores, língula y lóbulo medio. Extenso compromiso parenquimatoso en todos los lóbulos, con predominio de las opacidades en vidrio esmerilado. Algunos focos de condensación que predominan hacia el aspecto posterior del pulmón derecho y en ambas bases. Los focos de mayor tamaño se ubican en los segmentos superior y basal posterior del lóbulo inferior derecho. Enfisema pulmonar paraseptal leve, mayor en lóbulos superiores. No se observa derrame pleural significativo. Pericardio fino, sin derrame. Corazón de tamaño normal. Calcificaciones en vasos coronarios. Aorta torácica del de calibre conservado, con finas calcificaciones en el arco. Tronco de la arteria pulmonar de calibre normal. Vía venosa subclavia derecha con extremo distal insinuado en aurícula derecha. Linfonodos mediastínicos menores de 10 mm. Pequeños lesiones hipodensas en cuerpo vertebral de T9 de hasta 4 mm, no caracterizables en este estudio dado su pequeño tamaño, inespecíficas. Sonda enteral avanzada infradiafragmática.
Impresión: Neumonia multifocal COVID 19 conocida, con predominio de las opacidades en vidrio esmerilado. Bronquiectasias bilaterales e imágenes de contenido mucoso en algunas ramas segmentarias en lóbulo inferior derecho. Enfisema pulmonar. Ateromatosis aórtica y coronaria.